Tomografía computada de tórax
Descripción de hallazgos: Tráquea y grandes bronquios permeables, no observo bronquiectasias. Pulmones poco insuflados, atelectasia subsegmentaria bibasal. No hay nódulos pulmonares sospechosos. Las superficies de la pleura, y el pericardio no muestran alteraciones. Aorta torácica de calibre normal, que tortuosa. Esófago torácico levemente engrosado en forma difusa. Linfonodos paraesofágicos de 6 mm. Calcificación ateromatosa de troncos supraaórticos. Reservorio en pared torácica superior izquierda con extremo de catéter a nivel de la vena yugular izquierda, muy escasa representación de las venas yugular y subclavia izquierda, probablemente reflejando trombosis antigua parcialmente recanalizada.
Impresión diagnóstica: Hallazgos sugerentes de trombosis antigua parcialmente recanalizada de la vena subclavia y yugular izquierda. Leve engrosamiento del esófago torácico, leve aumento de tamaño de linfonodos paraesofágicos, inespecífico. Ateromatosis de la aorta torácica.